Tomografía computada de tórax

Hallazgos:
Examen técnicamente adecuado, con buena opacificación de la arteria pulmonar y sus ramas. Se identifica defectos de llene centrales, sugerentes de trombos de aspecto reciente en las arterias lobares, arterias segmentarias y subsegmentarias en ambos lóbulos superiores, lateral del LM y de lóbulos inferiores. Tronco de la arteria pulmonar de calibre normal, que mide 26 mm de diámetro. Ventrículo derecho de tamaño aumentado, con relación VD/VI mayor a 1. El resto de los grandes vasos mediastínicos sin alteraciones. No se observa adenopatías mediastínicas. No se observa derrame pleural ni pericárdico Árbol traqueo-bronquial principal permeable. No se identifican focos de condensación ni nódulos pulmonares sospechosos. Mínimo enfisema pulmonar centrolobulillar. Atelectasias segmentarias y subsegmentarias en ambas lóbulos inferiores Esqueleto torácico sin lesiones óseas destructivas evidentes. Disnea cálculo calcificado en el cuello vesicular. Gran imagen quística homogénea de 10 cm ubicada en la región lumbar derecha, posiblemente de de origen renal.

Impresión:
Tromboembolismo pulmonar de aspecto reciente bilateral, con signos tomográficos de sobrecarga de ventrículo derecho. Colelitiasis.